INFORME DE TC DE TÓRAX

HALLAZGOS:
Árbol traqueo-bronquial principal permeable. Leve engrosamiento bronquial difuso. Pulmón izquierdo disminuido de tamaño de forma severa, atrófico y con bronquiectasias y quistes pulmonares. Desviación del mediastino hacia la izquierda secundaria a atrofia pulmonar izquierda. Pulmón derecho con opacidades parcheadas en vidrio esmerilado y condensaciones, de predominio periférico y en los lóbulos inferiores. Que compromete todo los lóbulos pulmonares derechos. No se identifican nódulos pulmonares mayores de 5 mm de diámetro. Bronquiectasias cilíndricas en los segmentos del lóbulo superior y en el segmento apical del lóbulo inferior derecho. No se identifica derrame pleural. Pericardio sin alteraciones. Corazón levemente aumentado de tamaño. Ateromatosis aórtico coronario. Tronco de la arteria pulmonar de 34 mm de diámetro. Resto de los grandes vasos mediastínicos son de trayecto y calibre normales. Linfonodo paratraqueal inferior derecho aumentado de tamaño y 14 mm de diámetro, resto los linfonodos mediastínicos prominentes. Esqueleto torácico sin lesiones varias ni destructivas evidentes

IMPRESIÓN:
Neumonía multifocal con hallazgos altamente sugerentes de neumopatía por CoVID - 19. Atrofia pulmonar izquierda, con características descritas. Bronquiectasias cilíndricas pulmonares derechas. Leve cardiomegalia. Dilatación del tronco de la arteria pulmonar que puede representar hipertensión pulmonar. Ateromatosis aórtico coronaria.